Hallazgos:
Árbol traqueo-bronquial principal permeable. Pulmones sin imágenes de condensación. Nódulo sólido de 4 mm en el segmento lateral del lóbulo medio (imagen 212). Otro nódulo de 3 mm en la língula (imagen 205). Retículo periférico pulmonar bilateral, con algunas bronquiolectasias por tracción aisladas, más evidente hacia las bases. No se observa panal. Banda pleuroparenquimatosa apical derecha, de aspecto cicatricial. No se aprecia derrame pleural. Corazón de tamaño normal. Pericardio sin alteraciones. Grandes vasos mediastínicos permeables. Algunas placas ateromatosas calcificadas en el arco aórtico. No se observa linfonodos mediastínicos aumentados de tamaño. Se aprecia algunos linfonodos calcificados hiliares izquierdos. Esqueleto torácico sin evidencia de lesiones traumáticas ni destructivas. Contornos hepáticos levemente nodulares, con discreta mayor amplitud de las cisuras, reflejando daño hepático. Masa retroperitoneal izquierda de gran tamaño, parcialmente visible en el abdomen, desplaza el riñón izquierdo, rodea la aorta descendente e infiltra el hilio renal y la cúpula frénica de este lado, con algunas adenopatías retroperitoneales asociadas, concordante con diagnóstico de referencia. Nódulo de aspecto quístico renal izquierda.

Impresión diagnóstica:
Nódulos sólidos bilaterales de naturaleza indeterminada. Enfermedad pulmonar intersticial con patrón indeterminado para neumonía intersticial usual.